Hallazgos: Árbol tráqueo-bronquial principal permeable. Grandes vasos mediastínicos de trayecto y calibre normal. Pulmones bien insuflados, sin sombras de condensación. Se comparan los nódulos ubicados en: Ubicación Medida actual (mm) 1/08/2011 Lóbulo medio 3.5 3.5 Lóbulo medio 4 4 Lateral del LID 4 4.5 Basal anteromedial LII 4.5 4 No se observan otros nódulos Superficies pleurales normales. Linfonodos mediastínicos normales. Corazón de tamaño normal.
Impresión diagnóstica: Nódulos pulmonares sin cambios.